Hallazgos:
Vía aérea principal permeable. No se observan imágenes de condensación. Enfisema paraseptal bilateral. Tenues opacidades retículo-nodulares pulmonares periféricas bilaterales asociadas a algunas bronquiectasias y bronquiolectasias por tracción. Pequeños focos aislados de panalización en los lóbulos inferiores. No se observa derrame pleural ni neumotórax. Aorta de calibre conservado, con extensas placas de ateroma parietales, especialmente en la raíz y en el arco. Tronco de la arteria pulmonar de calibre normal. Corazón de tamaño normal, con extensas calcificaciones en el plano valvular aórtico, mitral y en arterias coronarias. No se observa derrame pericárdico. Linfonodos mediastínicos de tamaño normal. Pequeña hernia hiatal por deslizamiento.

Impresión:
Signos de enfermedad pulmonar difusa, con algunos elementos de fibrosis, con patrón compatible con UIP. Enfisema pulmonar. Valvulopatías aórtica y mitral. Ateromatosis cálcica aórtica y de arterias coronarias.